Informe de TC de tórax

Hallazgos:
Examen técnicamente adecuado, con buena opacificación de la arteria pulmonar y sus ramas. No se observan defectos de llene en el árbol arterial pulmonar compatibles con trombos. Tronco de la arteria pulmonar de 29 mm de diámetro. Cámaras cardiacas de tamaño aumentado, con relación VD/VI < 1. Grandes vasos mediastínicos de calibre y trayecto conservado. Placas de ateroma mixtas en aorta torácica, arterias coronarias y vasos supraaórticos. No se observan linfonodos mediastínicos aumentados de tamaño. Superficies pleurales y pericardio sin alteraciones. Árbol traqueo-bronquial principal permeable. Engrosamiento septal liso asociado opacidades parenquimatosas en vidrio esmerilado y pequeños focos de condensación de predominio perihiliar y hacia las bases, sugerentes de congestión pulmonar. No se identifican nódulos pulmonares sospechosos. Esqueleto torácico sin lesiones de aspecto agresivo.

Impresión diagnóstica:
Examen sin evidencias de tromboembolismo pulmonar. Signos de congestión pulmonar. Cardiomegalia. Ateromatosis aórtica, de arterias coronarias y de vasos supraaórticos.